Tomografía computada de tórax

Hallazgos:
Arbol traqueobronquial principal permeable. No se observan imágenes de condensación. Nódulo con atenuación en vidrio esmerilado en el segmento basal lateral derecho, mide 5 mm, sin cambios desde el año 2014. Persiste el nódulo paracisural derecho, sin cambios significativos, con el aspecto de linfonodo intrapulmonar. Finas bandas atelectasias basales izquierdas. Superficiales pleurales y pericardio sin alteraciones. Corazón de tamaño normal. Grandes vasos mediastínicos de calibre y trayecto conservados. No se observan adenopatías mediastínicas. Esqueleto torácico sin lesiones de aspecto agresivo. Algunas lesiones escleróticas en cuerpos vertebrales, con aspecto de focos de enostosis. Pequeño adenoma suprarrenal derecho.

Impresión diagnóstica:
Examen sin hallazgos sugerentes de diseminación en el tórax.